Tomografía computada de tórax

Descripción de hallazgos:
Enfisema pulmonar centrolobulillar y paraseptal. Densidades lineales con distorsión de la arquitectura en ambos lóbulos superiores, con aspecto de lesiones cicatriciales. Se identifica numerosos nódulos pulmonares bilaterales, de distintos tamaños, muchos de ellos calcificados. Los dos de mayor tamaño se ubican en los lóbulos superiores, uno en el segmento ápico posterior del izquierdo, de 1,5 cm y otro en el segmento anterior del lóbulo superior derecho de 18 mm. Este último presenta un contorno espiculado y contacta la con la superficie pleural mediastínica. Adenopatías hiliares bilaterales. No se observa linfonodos mediastínicos aumentados de tamaño. Cámaras cardíacas de tamaño normal. No se observa derrame pleural. Grandes vasos mediastínicos sin alteraciones, salvo algunas placas calcificadas en las paredes aórticas. Arteria pulmonar de calibre normal.

Impresión:
Enfisema pulmonar. Lesiones de aspecto cicatricial en ambos lóbulos superiores. Nódulos pulmonares bilaterales, algunos calcificados de aspecto benigno, otros no calcificados de naturaleza indeterminada, que en el contexto clínico del paciente pueden corresponder a enfermedad metastásica. El nódulo espiculado del lóbulo superior derecho pudiera corresponder a un primario pulmonar. Adenopatías hiliares bilaterales.